Tomografía computada de tórax
Descripción de hallazgos: Adecuada opacificación de la arteria pulmonar y sus ramas principales, no identificando defectos de llene compatibles con trombos. Dilatación del tronco de la arteria pulmonar, mide 35 mm. Corazón de tamaño global normal, con adecuada relación de las cámaras ventriculares. Leve dilatación de la aurícula izquierda. Calcificaciones coronarias y en planos valvular mitral y aórtico. Leve derrame pleural bilateral y laminar pericárdico de similar cuantía. Aorta torácica de calibre conservado, con placas ateromatosas hipodensas parcialmente calcificadas con algunas de aspecto irregular en el arco y en aorta descendente distal. Los troncos supraaórticos también muestran ateromatosis mixta. Adenopatía paratraqueal derecha, sin cambios. Tráquea y bronquios principales permeables, de paredes engrosadas. Los múltiples focos de condensación, bandas parenquimatosas retráctiles y opacidades en vidrio esmerilado de distribución peribroncovascular y perilobulillar, que en su mayoría persisten sin cambios significativos. Discreta menor densidad de las opacidades del lóbulo inferior derecho. Persisten la disminución de volumen, la distorsión de la arquitectura pulmonar y la dilatación bronquial. No han aparecido nuevos focos de condensación Fracturas costales derechas e izquierdas con signos de consolidación en evolución. El resto del estudio sin nuevos hallazgos.
Impresión diagnóstica: Estudio sin signos de tromboembolismo pulmonar. Neumonía multifocal con signos de organización que no ha variado significativamente respecto a estudio previo Persiste el derrame pleural bilateral y pericárdico laminar. Dilatación de la arteria pulmonar. Extensa enfermedad ateromatosa aórtica y ateromatosis coronaria.